Tomografía computada de tórax

Hallazgos:
La aorta torácica es de calibre normal. Hay extensas calcificaciones en el plano valvular aórtico, compatibles con estenosis aórtica. Calcificaciones a nivel de la raíz aórtica. No se observa calcificaciones.a partir de la unión sinotubular y en el resto de la aorta ascendente. Existe moderada calcificación a nivel del arco distal, istmo y aorta descendente. Extensas calcificaciones en los tres vasos coronarios. Corazón de tamaño normal, no observo alteraciones pericárdicas. Arteria pulmonar de calibre normal. Pequeña hernia hiatal. No observo derrame pleural. En los cortes que incluyen abdomen se observa varias lesiones hipodensas hepáticas que pueden corresponder a quistes. En el parénquima pulmonar se observa un nódulo parcialmente calcificado, de 2-3 mm en el lóbulo superior izquierdo.

Impresión:
No se observa calcificación en la aorta ascendente. Calcificaciones extensas comprometiendo el plano valvular y la raíz aórtica, además de las arterias coronarias. Calcificacion leve a moderada del istmo y la aorta descendente. No se observa dilatación aórtica. Lesiones quísticas hepáticas.